INFORME DE TC DE TÓRAX

HALLAZGOS:
Aorta de calibre y trayecto conservados en todos sus segmentos. No se observan imágenes sugerentes de hematomas intramurales ni flaps de disección. La aorta ascendente mide 38 mm, y la descendente 28 mm de diámetro. Tronco de la arteria pulmonar de 30 mm de diámetro. Corazón de tamaño normal. Linfonodos mediastínicos de tamaño normal. Superficies pleurales y pericardio sin alteraciones. Árbol traqueo-bronquial principal permeable. Pulmones adecuadamente insuflados, sin imágenes de condensación ni nódulos. Bandas atelectásicas subsegmentarias basales izquierdas. Esqueleto torácico sin lesiones.

IMPRESIÓN:
Examen sin evidencia de síndrome aórtico agudo. Aumento de calibre del tronco de la arteria pulmonar sin otros hallazgos asociados.